TC de tórax

Hallazgos:
Mediastino libres, sin evidencia de adenopatías. Tampoco se observan ganglios aumentados de tamaño en la regiones mamaria interna o axilar. Tráquea y vía aérea central permeables. Pulmones poco insuflados, de volumen y arquitectura conservados, sin demostrar nódulos sospechosos en signos de linfangitis. En cuadrantes superiores de mama derecha se observa un tumor correspondiente a la lesión primaria, que mide aproximadamente 5 cm. Ateroma parcialmente calcificado de la aorta torácica.

Impresión:
Neoplasia mamaria, no se demostró evidencias de diseminación intratorácica.